Hallazgos:
Examen limitado por artefacto de movimiento respiratorio. Vía aérea central permeable. Bronquiectasia varicosa aislada del lóbulo inferior izquierdo. Pulmones poco insuflados, con atelectasia pasiva parcial de lóbulos inferiores. Se dispone de estudios previos, entre ellos tomografía computada de abril 2018. Con respecto a tomografía previa persiste múltiples nódulos pulmonares bilaterales de forma irregular, en su mayoría mixtos, a modo de ejemplo un nódulo de 18 mm en el lóbulo superior izquierdo con una porción sólida de 8 mm (imagen 48) no observo nuevas opacidades pulmonares ni áreas de condensación. Derrame pleural bilateral de leve cuantía. Corazón aumentado de tamaño, gran dilatación bi auricular. Catéter de hemodiálisis yugular derecho con extremo en aurícula derecha. Múltiples fracturas costales que no eran evidentes en estudio previo. Acuñamiento del 10º cuerpo vertebral compatible con fractura flexo compresiva, sin cambios. Persiste dilatación del tronco de arteria pulmonar.

Impresión diagnóstica:
Múltiples nódulos pulmonares mixtos, que permanecen estables, sugerente de lesiones neoplásicas de lento crecimiento. Fracturas costales bilaterales. Resto sin cambios.